INFORME DE TC DE TÓRAX
HALLAZGOS: Árbol traqueo-bronquial principal permeable. No se identifica imágenes de condensación. Nódulo de 5 mm en el segmento lateral del lóbulo medio (imagen 184). Se identifican algunos nódulos poligonales bilaterales, el mayor en el segmento superior del lóbulo inferior derecho de 5 mm (imagen 125) sugerentes de linfonodo intrapulmonar. Opacidades reticulares subpleurales de predominio en los lóbulos inferiores, con algunas bronquiectasias y bronquiolectasias por tracción, sin panalización. Superficies pleurales y pericardio sin alteraciones. Corazón de tamaño normal. Aumento del calibre del tronco de la arteria pulmonar mide hasta 36 mm. Aorta elongada, con calcificaciones parietales del arco aórtico, del los troncos supraaórticos, de la aorta descendente y con extenso compromiso de las arterias coronarias. Linfonodo prevascular derecho de 9 mm en su eje menor. No se identifican otros linfonodos mediastínicos aumentados de tamaño. Esqueleto torácico sin lesiones óseas traumáticas ni destructivas evidentes. Cambios degenerativos dorsolumbares. Pequeño nódulo calcificado en el lóbulo tiroideo izquierdo. Colelitiasis. Extremo de catéter en el lumen de la vena cava inferior.
IMPRESIÓN DIAGNÓSTICA: Signos de enfermedad pulmonar difusa, con patrón indeterminado. Pequeño nódulo pulmonar derecho, de carácter indeterminado. Aumento de calibre del tronco de la arteria pulmonar. Extensa ateromatosis aortocoronaria.